Hallazgos: Tráquea y bronquios principales permeables. No se observan focos de consolidación. Enfisema centrolobulillar avanzado y paraseptal en ambos pulmones, distribuido fundamentalmente en los lóbulos superiores Nódulo de 1 mm en el segmento apical del lóbulo superior derecho. Opacidad nodular de 9 mm paracisural derecha. Nódulo de 3 mm en el segmento anterior del lóbulo medio. Nódulo de 2 mm en el segmento posterior del lóbulo medio. Nódulo de 1 mm en el segmento ápico posterior del lóbulo superior izquierdo. Bronquiectasias aisladas en el lóbulo medio. Disminución de volumen del lóbulo superior izquierdo. Opacidad nodular de de 14 x 27 mm, de contornos irregulares en su segmento apicoposterior, asociado a imágenes densas en su periferia. Grandes vasos mediastínicos de trayecto y calibre normales, con algunas placas de ateroma calcificadas en al aorta y tronco supraaórticos. Corazón de tamaño conservado. No se observan linfonodos mediastínicos aumentados de tamaño. En la región del ligamento gastrohepático se identifica una masa heterogénea de aproximadamente 52 x 46 mm, bien delimitada, que impresiona depender del lóbulo hepático izquierdo, con algunas imágenes densas en la periferia ¿calcificaciones? ¿clips quirúrgicos?. Aumento de calibre de la vía biliar extrahepática, mide aproximadamente 10 mm a nivel del colédoco. Imagen de aspecto quístico de aproximadamente 40 x 33 mm en relación al polo superior del riñón izquierdo.
Impresión diagnóstica: Enfisema pulmonar. Lesión focal en el lóbulo superior izquierdo de contorno irregular. Considerar en el diagnostico diferencial lesión neoplásica versus cambios postquirúrgicos. Nódulos pulmonares de naturaleza indeterminada. Ateromatosis cálcica de aorta y tronco supraaórticos. Masa en la región gastrohepática. Se sugiere estudiar dirigidamente con TC de abdomen y pelvis. Quiste renal izquierdo.